TC de tórax
Hallazgos: Vía aérea principal permeable, engrosamiento de las paredes bronquiales e impactaciones mucosas en la vía aérea distal de los lóbulos inferiores. Tubo traqueal con extremo distal a 52 mm de la carina. Moderado enfisema pulmonar centrolobulillar y paraseptal leve. Banda pleuroparenquimatosa con calcificaciones apical derecha, de aspecto secuelar. Condensaciones mal definidas que comprometen los segmentos basales posterior y lateral de los lóbulos inferiores. No se observa derrame pleural. Grandes vasos mediastínicos de calibre normal, calcificaciones aórticas y en el origen de los troncos supraaórticos. Catéter yugular derecho con extremo distal en vena cava superior. Sonda enteral con extremo distal en el tercio distal del esófago. No se observan linfonodos mayores de 10 mm. Corazón de tamaño normal, mínimo derrame pericárdico. Calcificaciones en arterias coronarias. Sin lesiones óseas de aspecto agresivo. Secuelas de fracturas costales anteriores y posteriores bilaterales.
Impresión: Hallazgos compatibles con neumonía de lóbulos inferiores. Ateromatosis aortocoronaria. Sonda enteral con extremo distal en esófago. Enfisema pulmonar.